Hallazgos:
Árbol tráqueo-bronquial principal permeable. Grandes vasos mediastínicos de trayecto y calibre normal. Corazón de tamaño normal. Pulmones con imágenes de relleno alveolar bibasales mayor a derecha, asociados a atelectasias lineales que determinan disminución de volumen de los segmentos basales de los lóbulos inferiores. No se visualizan nódulos. Se observa leve derrame pleural bilateral laminar. No se observa linfonodos mediastínicos aumentados de tamaño. Destaca pequeño linfonodo de 4 mm paracardiaco.

Impresión:
Condensaciones bibasales, posiblemente atelectásicas. Leve derrame pleural bilateral.